TC de tórax
Descripción de hallazgos: Tráquea y bronquios principales permeables. En el segmento superior del lóbulo inferior derecho persiste un nódulo de 4 mm, y adyacente a él un área mal delimitada, nodular, en vidrio esmerilado, de aproximadamente 20 mm, ambos sin cambios. Bronquioectasias cilíndricas, asociadas a una atelectacia cicatricial del lóbulo medio, estables. Se observa otras atelectasias planas en el lóbulo superior derecho y ambos lóbulos inferiores. No se observa derrame pleural. Calcificaciones aórticas y coronarias. No hay adenopatías mediastínicas. Aorta descendente tortuosa. La estructura ósea no ofrece cambios significativos respecto de estudio previo.
Impresión: Nódulo sólido del lóbulo inferior derecho y un nódulo subsólido adyacente, estables. Atelectasias cicatriciales y bronquiectasias cilíndricas, según lo descrito. Ateromatosis aorto-coronaria.